TC de tórax

Hallazgos:
Examen limitado por artefacto de movimiento respiratorio. Vía aérea principal permeable. Focos de relleno alveolar distribución parcheada peribroncovasculares y periféricos en los lóbulos superiores, mayor a derecha y en el lóbulo medio. Derrame pleural laminar bilateral. Grandes vasos mediastínicos permeables y de calibre conservado. Calcificaciones en la raíz aórtica. Corazón de tamaño normal, sin derrame pericárdico. No se observa adenopatías mediastínicas. Linfonodo hiliar derecho de 12 mm. Osteólisis, acuñamiento y colapso de los cuerpos vertebrales T11 y T12, con adecuado alineamiento del muro posterior vertebral. Fractura conminuta de la cabeza de la clavícula izquierda. Secuelas de fracturas costales.

Impresión diagnóstica:
Focos de relleno alveolar bilaterales de aspecto inflamatorio - infeccioso. Derrame pleural laminar bilateral. Pequeña adenopatía hiliar derecha, inespecífica. Fractura conminuta de clavícula izquierda y fracturas vertebrales dorsales inferiores.